Informe de TC de tórax
Hallazgos: Vía aérea principal permeable. Leve engrosamiento bilateral de las paredes bronquiales. Algunos fenómenos de impactación mucosa de la vía aérea periférica. No se observa focos de condensación ni nódulos pulmonares sospechosos. Pequeñas densidades nodulares de 2 mm en el parénquima pulmonar adyacente a la cisura mayor derecha, sin cambios. Bronquiectasia aislada en segmento lingular inferior. Foco fibrótico nodular en la región medial paraverterbral del lóbulo inferior derecho, que pudiera ser de origen cicatricial. Tenues opacidades reticulares periféricas en el pulmón derecho, ya presentes en estudio previo, posiblemente cambios postactínicos. No se observa derrame pleural. Grandes vasos del mediastino permeables y de calibre conservado. Corazón de tamaño normal. Linfonodos mediastínicos menores de 10 mm. No se observa adenopatías axilares. Cambios de aspecto post tratamiento en la región mamaria derecha. Dudoso aumento de densidad del cuerpo vertebral C6, que no es visible completamente en este estudio ni comparable con TC previa.
Impresión: Examen sin cambios significativos respecto a estudio previo.